DESCRIPCIÓN DE HALLAZGOS: Árbol tráqueo-bronquial principal permeable. Secreciones en la traquea. Grandes vasos mediastínicos sin cambios al comparar con estudios previos. Pulmones bien insuflados, sin imágenes de condensación. Bandas atelectásicas subsegmentarias basales. Opacidad nodular en vidrio esmerilado de 7 mm en el LII sin variaciones al comparar con examen del Junio. No se observa derrame pleural. No se observa linfonodos mediastínicos aumentados de tamaño. Adenopatías retrocrurales de hasta 8 mm. Adenopatía cervical inferior izquierda de leve mayor tamaño, mide actualmente 25 mm de diámetro mayor y media 23 mm. Corazón de tamaño normal.
IMPRESIÓN: Adenopatías retrocrurales y cervical inferior izquierda. Opacidad nodular en vidrio esmerilado izquierda sin variaciones.